TC DE TÓRAX

DESCRIPCIÓN DE HALLAZGOS:
Árbol tráqueo-bronquial principal permeable. Grandes vasos mediastínicos de trayecto y calibre normal. Pulmones bien insuflados, sin imágenes de condensación. Respecto a examen previo persisten nódulos espiculados: Ubicación TC agosto 2012 (mm) TC actual (mm) segmento apical del lóbulo superior derecho 10 10 segmento apicoposterior del lóbulo superior izquierdo 10 10 segmento apicoposterior del lóbulo superior izquierdo 14 14 segmento lingular 18 18 segmento basal lateral del lóbulo inferior derecho 33 33 Nódulo cisural de 8 mm en segmento superior del LII, sin variaciones. Persiste la opacidad localizada a nivel paravertebral basal derecho y en segmento lingular inferior, sin variaciones. No se observa derrame pleural ni neumotórax. No se observa linfonodos mediastínicos aumentados de tamaño. Corazón de tamaño normal. Ateromatosis cálcica de aorta. Hemangioma vertebral en el cuerpo vertebral de T12 sin variaciones. Mastectomía radical derecha. En el tercio medio del esófago se ve una lesión mural de 17 mm, que impronta el lumen, retrospectivamente no ha variado desde abril 2012.

IMPRESIÓN:
Múltiples nódulos pulmonares, sin variaciones significativas con respecto a estudio previo. Las imágenes en vidrio esmerilado permanecen sin cambios respecto a examen anterior. Lesion mural esofagica, eventualmente estudiar con endoscopia.